Hallazgos:
Traquea y bronquios principales permeables. Campos pulmonares bien expandidos . No hay condensaciones. No hay signos de enfermedad de vía aérea pequeña. Enfisema centro acinar difuso. No se observa derrame pleural. Aorta descendente aumentada de calibre mide hasta 4,4 cm , el cayado mide hasta 4,5 cm . Existe importante ateromatosis en todo el trayecto de la aorta descendente , con placas calcicas y blandas en estas ultimas se observan al menos dos imágenes sugerentes de ulceras sin hematoma, aneurisma , ni disección . Corazón de tamaño normal. No hay derrame pericardio .

Impresión:
Ateromatosis difusa de aorta descendente con al menos dos ulceras sin disección, ni hematoma . Dilatación de la aorta descendente y del cayado aortico. Enfisema centroacinar difuso.